INFORME DE TC DE TÓRAX

HALLAZGOS:
Árbol traqueo bronquial principal permeable. Leve engrosamiento bronquial bilateral. No observo focos de condensación ni nódulos pulmonares sospechosos. Pequeño nódulo calcificado de 4 mm en el segmento posterior del lóbulo superior derecho. No observo derrame pleural. Corazón de tamaño normal. Mínimo derrame pericárdico. Grandes vasos mediastínicos de calibre y trayecto normales. Placas calcificadas aórticas. No observo linfonodos mediastínicos aumentados de tamaño. Esqueleto torácico sin lesiones óseas infiltrativas ni traumáticas evidentes.

IMPRESIÓN:
Leves cambios inflamatorios bronquiales. Mínimo derrame pericárdico. Ateromatosis aórtica.